TC de tórax

Descripción de hallazgos:
Lobectomía superior derecha. Atelectasia cicatricial y bronquiectasias comprometiendo gran parte del lóbulo inferior derecho. Persiste una lesión quística en el lóbulo medio alargada, de paredes muy finas, sin cambios. La segunda lesión quística de este lóbulo prácticamente no es visible, de paredes imperceptibles. El pequeño nódulo alargado en el extremo inferior de este lóbulo no presenta variaciones; mide aproximadamente 13 mm en el eje mayor. En el lóbulo inferior derecho ha aparecido una pequeña densidad nodular de 5 mm de diámetro. Opacidades lineales y en banda de aspecto cicatricial en el lóbulo inferior izquierdo, sin variaciones. Cambios post pleurodesis a derecha, con pequeño derrame residual en el seno costofrénico posterior, sin cambios. Corazón de tamaño normal. No se observa linfonodos mediastínicos aumentados de tamaño. Catéter de quimioterapia con su extremo distal en vena cava superior. Importante ascenso de la cúpula diafragmática derecha por disminución de volumen del pulmón de este lado.

Impresión:
Control de neoplasia pulmonar, sin cambios con respecto a examen previo, salvo aparición de pequeño nódulo solido en el lóbulo inferior derecho.